INFORME DE TC DE TÓRAX
HALLAZGOS: Vía aérea principal permeable. No se identifica focos de condensación. Mínimo enfisema paraseptal y trazas de enfisema centrolobulillar en el lóbulo superior izquierdo sin variación. Nódulo pulmonar de 3 mm en el segmento medial del lóbulo medio (imagen 175), no presenta cambios respecto al estudio previo. No se identifican nódulos pulmonares de reciente aparición. Muy tenue densidad dada peribroncovasculares en el segmento posterior del lóbulo superior derecho. Sin evidencia de derrame pleural. Grandes vasos mediastínicos permeables y de calibre normal. Corazón de tamaño normal, no se observa derrame pericárdico. No se observan adenopatías mediastínicas ni hiliares. Sin lesiones óseas de aspecto agresivo. Catéter con reservorio de quimioterapia con su extremo distal en aurícula derecha.
IMPRESIÓN: Pequeño nódulo pulmonar del lóbulo medio sin variaciones. Mínimo enfisema pulmonar. Tenues opacidades en vidrio esmerilado en el lóbulo superior derecho, de aspecto inflamatorio. Resto del estudio sin cambios.